Descripción de hallazgos: Árbol traqueo-bronquial principal permeable. Opacidades parcheadas en vidrio esmerilado de predominio periféricas, que comprometen todos los lóbulos pulmonares, condensantes hacia las bases. Bandas parenquimatosas subpleurales bibasales. Superficies pleurales y pericardio sin alteraciones. Corazón de tamaño normal. Grandes vasos mediastínicos de trayecto y calibre normales. No se observan linfonodos mediastínicos aumentados de tamaño. Esqueleto torácico sin lesiones. Diminución de la densidad hepática de forma difusa. Cálculos renales bilaterales de hasta 5 mm.
Impresión diagnóstica: Hallazgos altamente sugerentes de neumonía por COVID-19. Esteatosis hepática. Nefrolitiasis bilateral.